Tomografía computada de tórax

Hallazgos:
Árbol traqueo-bronquial principal permeable. Pulmones sin imágenes de condensación. Estabilidad de los nódulos de hasta 3 mm en el LSI (imagen 95 y 100), en el LM (imagen 175) y en el segmento superior del LID (imagen 177). No han aparecido nuevos nódulos. También persisten las tenues opacidades en vidrio esmerilado periféricas de ambas bases, sin cambios. Superficies pleurales sin alteraciones. Corazón de tamaño normal. Pericardio fino. La aorta ascendente mide 40 mm de diámetro, sin cambios. Restantes vasos mediastínicos de calibre y trayecto normales. Ateromatosis cálcica aortocoronaria y de troncos supraaórticos. Estabilidad de la adenopatía paratraqueal inferior derecha de 14 mm. No se observan otros linfonodos mayores de 10 mm. Reservorio de quimioterapia en la región pectoral izquierda, con extremo distal en vena innominada. No se observa lesiones óseas traumáticas ni infiltrativas evidentes. Cambios degenerativos en columna dorsolumbar. Esófago - entero anastomosis ascendida el tórax, sin cambios.

Impresión:
Estabilidad de nódulos pulmonares bilaterales y de la adenopatía paratraqueal inferior derecha. Persisten las tenues opacidades periféricas en vidrio esmerilado bibasales, sin cambios. Resto sin nuevos hallazgos que consignar.